TC de tórax

Hallazgos:
Árbol tráqueo-bronquial principal permeable. Bronquiectasias cilíndricas bilaterales. No se observa imágenes de condensación. Nódulo de 4 mm ubicado en el segmento superior del lóbulo inferior derecho. (Imagen 151, serie 1), otro pequeño nódulo de 2 mm en el segmento apical del lóbulo superior derecho (imagen 78 y un nódulo de 5 mm en el segmento superior del lóbulo inferior izquierdo (118). Superficies pleurales y pericardio sin alteraciones. Corazón de tamaño normal. Grandes vasos mediastínicos de trayecto y calibre normales. No se observa linfonodos mediastínicos aumentados de tamaño. Algunos linfonodos paratraqueales superiores derechos calcificados. Leve acuñamiento anterior de cuerpo vertebral T11. Esqueleto torácico sin lesiones infiltrativas evidentes.

Impresión:
Pequeños nódulos pulmonares bilaterales, de carácter indeterminado. Bronquiectasias bilaterales.